Hallazgos:
Vía aérea central permeable. Cambios post lobotomía inferior derecha, sin alteraciones del muñón. No observo nódulos, masas pulmonares sospechosas. No hay derrame pleural ni pericárdico. El corazón y los vasos del mediastino presentan calibre y trayecto normales., sin adenopatías mediastínicas. No se demostró lesiones óseas destructivas.

Impresión:
Sin evidencias de recidiva o diseminación de primario conocido.